TC de tórax

Descripción de hallazgos:
Árbol tráqueo-bronquial principal permeable. Condensaciones atelectásicas bibasales asociado a leve derrame pleural bilateral. Opacidades en banda de aspecto atelectásico izquierdas. Cambios post quirúrgicos pulmonares izquierdos, en relación a la língula. Neumotórax leve a izquierda con tubo de drenaje con extremo distal en LSI. Grandes vasos mediastínicos de trayecto y calibre normal. Corazón de tamaño normal con discreto derrame pericárdico. Gas en vena innominada izquierda posiblemente secundaria a punción venosa. Neumomediastino leve asociado a aumento de atenuación del tejido adiposo circundante, de origen post-quirúrgicos. No se observa linfonodos mediastínicos aumentados de tamaño. Extenso enfisema y aumento de volumen de partes blandas de la pared torácica antero lateral izquierda.

Impresión:
Cambios post quirúrgicos en pulmón izquierdo y en mediastino anterior, caracterizado por opacidades parenquimatosas, leve neumomediastino y neumotórax izquierdo. Tubo de drenaje izquierdo con extremo distal en LSI. Leve derrame pleural bilateral asociado a atelectasias adyacentes.